TC de tórax

Hallazgos:
Pulmones hipoinsuflados. Se identifican numerosos nódulos pulmonares de distintos tamaños, los mayores de aproximadamente de hasta 8 mm. de diámetro. El árbol tráqueo bronquial principal se observa permeable. Las estructuras vasculares mediastínicas no presentan alteraciones salvo abundantes placas calcificadas en las paredes aórticas. No se observa linfonodos mediastínicos aumentados de tamaño. Distension del esófago con líquido. Discreto aumento de tamaño de las cámaras cardíacas. Calcificaciones parietales aórticas. Calcificaciones en arterias coronarias. Lesion expansiva fusiforme en la pared toracica inferior derecha , bajo el plano muscular, de 7 cm de diámetro en su eje mayor, que impronta la superficie pleural. Tiene densidad de tejido adiposo.

Impresión:
Nódulos pulmonares bilaterales, posiblemente metástasis. Ateromatosis calcica aortica y coronaria. Tumor de estirpe lipomatosa en pared toracica derecha.